TOMOGRAFÍA COMPUTADA DE TÓRAX
DESCRIPCIÓN DE HALLAZGOS: Examen técnicamente adecuado, con buena opacificación de la arteria pulmonar y sus ramas. Se identifican defectos de llene compatibles con trombos en las ramas para los segmentos basales anteromedial, basal posterior y basal lateral del LII. Tronco de la arteria pulmonar de 21 mm de diámetro. Cámaras cardiacas de tamaño conservado, con relación VD/VI < 1. Grandes vasos mediastínicos sin alteraciones. No se observan linfonodos mediastínicos aumentados de tamaño. Derrame pleural bilateral leve, mayor a izquierda. Árbol traqueo-bronquial principal permeable. Focos de condensación y atelectasia en ambos lóbulos inferiores asociado a áreas en vidrio esmerilado. Esqueleto torácico sin lesiones traumáticas ni infiltrativas evidentes.
IMPRESIÓN DIAGNÓSTICA: Tromboembolismo pulmonar agudo de ramas segmentarias del lóbulo inferior izquierdo. Focos de condensación , atelectasias basales bilaterales y áreas en vidrio esmerilado, inespecíficas, en contexto de TEP considerar infarto pulmonar.